TC DE TÓRAX

HALLAZGOS:
Árbol tráqueo bronquial principal permeable. No se observa imágenes de condensación ni nódulos mayores de 4 mm. Superficie pleural y pericardio sin alteraciones. Corazón de tamaño normal. Tronco de la arteria pulmonar de calibre normal mide 23 mm de diámetro. Grandes vasos mediastínicos de trayecto y calibre conservado. No se observa linfonodos mediastínicos aumentados de tamaño. Nódulo hipodenso tiroideo izquierdo de 13 mm. Presencia de tejido tímico en mediastino anterior. Esqueleto óseo torácico sin lesiones traumáticas ni infiltrativas.

IMPRESIÓN:
Examen sin evidencias de diseminación torácica de su enfermedad de base.